DESCRIPCIÓN DE HALLAZGOS: Árbol traqueo-bronquial principal permeable. Extensa condensación del lóbulo superior izquierdo, con áreas de vidrio esmerilado y engrosamiento de los septos intralobulillares, asociado a focos de condensación de distribución peribroncovascular y periférica del lóbulo inferior izquierdo y la lingulal. Leve enfisema pulmonar paraseptal en ambos lóbulos superiores. Superficies pleurales y pericardio sin alteraciones. Corazón de tamaño normal. Grandes vasos mediastínicos de trayecto y calibre normales. Adenopatias mediastínicas paratraqueales izquierdas y subaórticas, de hasta 11 mm. Esqueleto torácico sin lesiones traumáticas ni infiltrativas evidentes. Incidentalmente se identifica pequeño cálculo no obstructivo de 3 mm en el grupo pielocaliciario inferior izquierdo.
IMPRESIÓN: Extensa condensación del lóbulo superior izquierdo que compromete língula y lóbulo inferior y adenopatías mediastínicas, hallazgos de probableetiologia infecciosa. Leve enfisema pulmonar en ambos lóbulos superiores. Nefrolitiasis izquierda no obstructivo.